Informe de TC de tórax
Antecedentes: Neoplasia recto. Control. Comparación: Tomografía de mayo de 2019.
Hallazgos: Tráquea y bronquios permeables. Dilatación bronquial cilíndrica basal bilateral. Parénquima. Persisten los pequeños nódulos pulmonares derechos sin cambios, de hasta 7 mm. No han aparecido otros nódulos. Leve enfisema pulmonar. Pleura normal. Grandes vasos mediastínicos y corazón sin variaciones. Vía venosa en vena cava superior. Linfonodos hiliares y mediastínicos normales. Esófago normal. Estructura ósea sin lesiones. Pared torácica sin hallazgos.
Impresión: Pequeños nódulos derechos sin cambios.